Informe de TC de tórax

Descripción de hallazgos:
Árbol traqueo bronquial principal permeable. Leve engrosamiento de las paredes bronquiales bilateral en lóbulos inferiores, mayor a derecha. Focos de relleno alveolar periféricos y fenómenos atelectásicos en los lóbulos inferiores. Pequeño nódulo pulmonar de 2 mm en el segmento apical del lóbulo superior derecho y nódulo de 5 mm en el segmento basal lateral del lóbulo inferior derecho. Derrame pleural bilateral laminar. No se observa neumotórax. Grandes vasos mediastínicos de trayecto y calibre normales. Cardiomegalia, con predominio de cavidades izquierdas. No se observa derrame pericárdico. Ateromatosis calcificada de aorta y coronarias. No se observan linfonodos mediastínicos aumentados de tamaño. Apalstamiento de cuepos vertebrales dorsales medios e inferiores, con mayor compromiso de T9.

Impresión:
Focos de relleno alveolar bibasales. Derrame pleural laminar bilateral. Cardiomegalia. Pequeños nódulos pulmonares derechos de naturaleza indeterminada. Ateromatosis aorto coronaria.